Tomografía computada de tórax
Descripción de hallazgos: Foco de condensación paramediastínico en el segmento apical del lóbulo superior derecho. Focos de condensación en ambos lóbulos inferiores. Derrame pleural bilateral de leve a moderada cuantía. El árbol traqueo bronquial principal se observa permeable. Algunas calcificaciones en tráquea. Cámaras cardíacas aumentadas de tamaño. No se observa derrame pericárdico. Abundantes placas calcificadas en las paredes aórticas. Calcificaciones en arterias coronarias.